Tomografía computada de tórax
Hallazgos: Aorta torácica de calibre normal, con ateroma leve del arco y segmento descendente. Arteria pulmonar aumentada de calibre, mide 36 mm. Ramas principales e intrapulmonares permeables sin evidencia tromboembolismo. Los ejes venosos yugular - Subclavio a ambos lados se ven permeables al igual que la vena cava superior. Dilatación moderada de aurícula derecha. La aurícula izquierda presenta dilatación severa con paredes parcialmente calcificadas, orejuela permeable. Adosado a su pared posterolateral derecha se observa un trombo pediculado de 34 mm. Prótesis de mecánica de la válvula mitral. Tubo traqueal bien posicionado. Tráquea y bronquios centrales permeables. Impactación mucosa en bronquios segmentarios basales bilaterales. Pulmones poco insuflados, atelectasia pasiva compresiva de los segmentos basales de ambos lóbulos inferiores. En imagen de abdomen superior se observa defectos de perfusión en el bazo compatibles con infartos. Sonda enteral por esófago torácico con extremo distal a nivel gástrico.
Impresión diagnóstica: Trombo cavitario de aurícula izquierda. Cardiomegalia severa, dilatación muy severa de la aurícula izquierda. Signos de hipertensión pulmonar. Atelectasia parcial de lóbulos inferiores, de tipo pasiva.